TC de tórax

Hallazgos:
Tráquea y bronquios principales permeables. Pequeños nódulos pulmonares de 4-5 mm. en segmento ápico posterior del lóbulo superior izquierdo, segmento anterior del lóbulo superior derecho, y lingular inferior. Otras pequeñas opacidades subpleurales inespecíficas en lóbulos inferiores, lóbulo inferior izquierdo presenta una atelectasia plana. No hay derrame pleural ni pericárdico. Calcificaciones de la aorta y las coronarias. Reservorio para quimioterapia pared torácica superior izquierda con extremo distal de catéter en vena cava superior. No se demostró adenopatías.

Impresión:
Pequeños nódulos pulmonares de aspecto indeterminado. Atelectasia basal izquierda.